Informe de TC de tórax
Descripción de hallazgos: Tráquea y bronquio principal permeable. Estructuras vasculares mediastínicas de trayecto y calibre normales. Placas de ateroma no calcificado en el arco aórtico Corazón de tamaño normal. Pericardio fino. No se observa derrame pleural. Escasas densidades centrolobulillares, particularmente en lóbulos superiores, posiblemente bronquiolitis respiratoria asociada a hábito tabáquico. Nódulo sólido poligonal periférico de 3 mm de diámetro en el lóbulo medio (imagen 173), con aspecto de linfonodo. Nódulo sólido 3 mm en el lóbulo inferior derecho (imagen 260). Nódulo sólido 2 mm diámetro el lóbulo superior izquierdo (imagen 102). Nódulo tiroideo izquierdo de 12 mm.
Impresión: Tenues densidades centrolobulillares posiblemente por bronquitis respiratoria asociada a hábito tabáquico. Pequeños nódulos pulmonares de naturaleza indeterminada. Ateromatosis aórtica. Nódulo tiroideo.